TC de tórax
Descripción de hallazgos: Vía aérea central permeable con secreciones en tráquea. Pulmones con artefacto de movimiento respiratorio, que limita la evaluación de lóbulos inferiores. Focos parcheados de vidrio esmerilado en segmento superior del lóbulo inferior derecho. Masa espiculada peribroncovascular de 36 mm con densidad de partes blandas en la periferia del segmento anterior del lóbulo superior izquierdo, retrae la pleura anterior y mediastínica y oblitera la vía aérea subsegmentaria, su distancia mínima a la pared torácica es de 1 cm. Nódulo sólido subpleural basal lateral izquierdo de 6 mm. No identifico derrame pleural ni neumotórax. Corazón de tamaño normal, sin derrame pericárdico. Grandes vasos mediastínicos de trayecto y calibre normal. Ateromatosis aórtica y de arterias coronarias. Catéter venoso yugular izquierdo con extremo en vena cava superior. No identifico adenopatías mediastínicas ni axilares. Masa retroperitoneal sólida de 40 mm, posterior a la vena cava inferior, a nivel de la confluencia de las venas renales, a la cual comprime. Foco de enostosis en L1. No identifico lesiones óseas de aspecto agresivo. Imagen hipodensa renal derecha de 57 mm, que puede corresponder a quiste.
Impresión diagnóstica: Masa pulmonar del segmento anterior del lóbulo superior izquierdo de aspecto neoplásico. Nódulo sólido subpleural basal lateral izquierdo, indeterminado. Focos de vidrio esmerilado en lóbulo inferior derecho, posiblemente inflamatorios. Ateromatosis aórtica y coronaria. Masa retroperitoneal derecha, que puede corresponder a una adenopatía, se sugiere complementar con estudio contrastado a abdomen y pelvis.